TC de tórax
Hallazgos: En el LM se observa una formación triangular densa, compatible con un mucocele calcificado, con prolongaciones laterales. Mide 25 x 25 mm aproximadamente. Se asocia a hiperinsuflación y disminución de la perfusión distal, hallazgo compatible con una atresia bronquial. El resto del parénquima pulmonar es de morfología en y densidad normal. No se observan focos de condensación u otras imágenes nodulares. Pequeño granuloma calcificado en LM. Superficies pleurales normales. Grandes vasos del mediastino de trayecto y calibre normal. Corazón de tamaño normal. No se observan linfonodos hiliares o mediastínicos aumentados de tamaño.
Impresión: Hallazgos tomográficos compatibles con atresia bronquial localizada derecha.